TC DE TÓRAX

HALLAZGOS:
Adecuado contraste de la arteria pulmonar y sus ramas, no se observa defectos de llenado que sugieran trombos. Tronco de la arteria pulmonar de calibre normal, mide 22 mm. Corazón de tamaño normal, no se observa derrame pericárdico. Linfonodos mediastínicos e hiliares de hasta 10 mm. No se observa derrame pleural. Discreta dilatación de arterias bronquiales derechas hasta 3 mm. Vía aérea principal permeable. Extenso compromiso pulmonar caracterizado por vidrio esmerilado peribroncovascular y periférico parcheado en todos los lóbulos, en algunas áreas asociado a engrosamiento septal, focos de condensación en el lóbulo inferior izquierdo. Bronquiectasias varicosas y quísticas en el lóbulo inferior izquierdo, que se encuentra disminuido de volumen, además presenta algunas calcificaciones. No se identificaron lesiones óseas de carácter agresivo. Varias lesiones hipodensas hepáticas, posiblemente quistes.

IMPRESIÓN:
Sin evidencia de tromboembolismo pulmonar. Neumonía multifocal extensa, con características altamente sugerentes de Covid 19. Atelectasia cicatricial del lóbulo inferior derecho. Leve dilatación de arterias bronquiales derechas.